TC de tórax
Hallazgos: Árbol traqueo bronquial principal permeable. No se observa focos de condensación. Banda atelectásica basal derecha. En el segmento apical del lóbulo inferior izquierdo se observa un nódulo con atenuación en vidrio esmerilado de 5 mm (imagen 45/90). No se identifica derrame pleural ni pericárdico. Corazón de tamaño normal. Ateromatosis calcificada de la aorta y de arterias coronarias. No se observa placas calcificadas en la aorta ascendente ni en la raíz aórtica. Grandes vasos mediastínicos de calibre y trayecto conservados. No se identifica linfonodos mediastínicos aumentados de tamaño. Esqueleto torácico sin lesiones infiltrativas evidente. Secuelas de fracturas costales izquierdas.
Impresión: Pequeño nódulo pulmonar izquierdo, de naturaleza indeterminada. Ateromatosis aortocoronaria.